Tomografía computada de tórax
Hallazgos: Adecuada opacificación del tronco de la arteria pulmonar y sus ramas. No se observan defectos de llenado sugerentes de trombos en ramas principales y segmentarias. El tronco de la arteria pulmonar alcanza 36 mm de diámetro. El calibre de las arterias bronquiales se encuentra dentro del rango normal. Cardiomegalia global, con relación entre el diámetro del ventrículo derecho y el ventrículo izquierdo mayor a 1. Calcificaciones del anillo valvular aórtico y mitral de escasa cuantía. No se observan adenopatías mediastínicas ni derrame pericárdico. Placas ateromatosas calcificadas aórticas y de ramas principales, no estenosantes. Leve derrame pleural bilateral. Atelectasias pasivas subsegmentarias bibasales. Pequeño nódulo completamente calcificado de 4 mm en segmento anterior del lóbulo superior derecho, de aspecto benigno.
Impresión diagnóstica: Examen negativo para TEP de ramas principales y segmentarias. Cardiomegalia global con signos de sobrecarga de ventrículo derecho e hipertensión pulmonar.